Informe de TC de tórax
Hallazgos: Árbol traqueo-bronquial principal permeable. Pulmones adecuadamente insuflados, sin imágenes de condensación ni nódulos. Bronquiectasias cilíndricas en ambos lóbulos superiores, mayores a derecha, de aspecto cicatricial. Superficies pleurales y pericardio sin alteraciones. Corazón de tamaño normal. Grandes vasos mediastínicos de trayecto y calibre normales. El tronco de la arteria pulmonar mide 28 mm de diámetro mayor. Calcificaciones valvulares aórticas. Linfonodos mediastínicos subcarinales de hasta 11 mm. Algunos linfonodos paratraqueales derechos calcificados. Colelitiasis. Quiste renal izquierdo de aspecto simple. Imágenes de densidad metálica intraabdominales, que pueden corresponder a perdigones. Cambios degenerativos en esqueleto torácico.
Impresión diagnóstica: Bronquiectasias apicales bilaterales, de aspecto cicatricial. Adenopatías mediastínicas hasta 11 mm.